Descripción de hallazgos:
Árbol traqueo-bronquial principal permeable. Escasas secreciones a nivel de la tráquea. Engrosamiento difuso de las paredes bronquiales, mayor en lóbulos inferiores. Pequeños focos de relleno alveolar en los lóbulos inferiores de distribución periférica. Atelectasias subsegmentarias en língula y lóbulo medio. No se observa nódulos pulmonares sospechosos. No se observa derrame pleural. Pericardio sin alteraciones. Corazón de tamaño normal. Grandes vasos mediastínicos de trayecto y calibre normales. Ateromatosis cálcica aórtica. Linfonodos mediastínicos de tamaño normal. Esqueleto torácico sin lesiones traumáticas ni infiltrativas evidentes. Cálculo calcificado en el seno renal derecho de 4 mm.

Impresión:
Pequeños focos de relleno alveolar bibasales de aspecto inflamatorio-infeccioso. Ateromatosis cálcica aórtica. Nefrolitiasis derecha.